Hallazgos: Árbol traqueo-bronquial permeable. No se observan imágenes de condensación ni nódulos sospechosos. No se observa derrame pleural. Corazón de tamaño normal. Grandes vasos del mediastino de trayecto y calibre normal. Ateromatosis cálcica de las paredes aórticas, carotideos y coronaria izquierda. Unión distal del tronco braquiocefálico con carótida común izquierda previo a arco aórtico, sin significado patológico. No se observan linfonodos mediastínicos mayores a 10 mm. Esqueleto torácico sin lesiones traumáticas ni infiltrativas evidentes. Espondilosis multisegmentaria.
Impresión diagnóstica: Examen sin hallazgos significativos.